Tomografía computada de tórax

Hallazgos:
Árbol traqueo-bronquial principal permeable. Tenues opacidades subpleurales en el segmento basal posterior derecho, que pudiesen corresponder a fenómenos hipoventilatorios. Nódulo sólido periférico de 6 mm, en segmento basal lateral del lóbulo inferior derecho (imagen 217), bien delimitado, con una fina prolongación a la superficie pleural. No se observan focos de condensación. Superficies pleurales y pericardio sin alteraciones. Corazón de tamaño normal. Grandes vasos mediastínicos de trayecto y calibre normales. El tronco de la arteria pulmonar mide 27 mm. Ateromatosis cálcica de la aorta ascendente, descendente y del arco aórtico. No se observan linfonodos mediastínicos aumentados de tamaño. Tornillo de anclaje en la cabeza humeral derecha. No se observan lesiones óseas de aspecto agresivo. Quiste renal izquierdo.

Impresión:
Nódulo sólido en el lóbulo inferior derecho, inespecífico. Se sugiere controlar en 6- 12 meses. Ateromatosis aórtica.